INFORME DE TC DE TÓRAX
HALLAZGOS: Árbol traqueobronquial principal permeable. Leve engrosamiento bronquial bilateral. Bandas atelectásicas bibasales, en LM y língula. Parénquima pulmonar sin imágenes de condensación. Pequeños nódulos pulmonares no mayores de 4 mm. Enfisema pulmonar con bullas apicales bilaterales, de mayor tamaño en el lado izquierdo. Superficies pleurales y pericardio sin alteraciones. Corazón de tamaño normal. Algunas calcificaciones parietales en arterias coronarias. Grandes vasos mediastínicos de trayecto y calibre normales. Calcificaciones parietales en arco aórtico y aorta descendente. En el territorio vascular pulmonar se observan tenues zonas de menor densidad, particularmente a derecha, que podrían corresponder a trombos. No se observan linfonodos mediastínicos aumentados de tamaño. No se aprecia lesiones óseas traumáticas ni destructivas. Cambios degenerativos de la columna vertebral. Tiroides aumentada de volumen y con nódulos en su espesor. Pequeña lesión focal hepática derecha, posiblemente hemangioma.
IMPRESIÓN DIAGNÓSTICA: Bandas atelectásicas basales izquierdas. Enfisema pulmonar. Tenues imágenes hipodensas en la circulación pulmonar que pudieran corresponder a trombos. Se sugiere evaluar con angioTC si clinicamente se justifica. Ateromatosis aortocoronaria. Bocio nodular.